TC de tórax

Hallazgos:
Tubo traqueal situado a 48 mm de la carina. Ascenso del hemidiafragma derecho. Atelectasias en ambos lóbulos inferiores, mayor derecha, de similiar cuantía respecto a estudio previo. Imagen de condensación en el segmento posterior del lóbulo superior derecho, de leve menor tamaño. No se observan nódulos pulmonares. Derrame pleural bilateral marginal, sin cambios. No se observa derrame pericárdico. Corazón de tamaño normal. Trombosis parcial de la vena yugular interna derecha y pequeño trombo residual en la vena cava superior. Aorta torácica y arteria pulmonar de calibre conservado. No se observan adenopatías hiliares o mediastínicas. Catéter yugular izquierdo con extremo distal en vena cava superior. Catéter subclavio derecho con extremo distal insinuado en vena cava superior. Sonda enteral avanzada en abdomen. Estructura ósea sin lesiones destructivas o infiltrativas.

Impresión:
Atelectasia bilaterales, mayor a derecha, sin cambios significativos. Condensación del lóbulo superior derecho, de leve menor tamaño. Trombosis de la vena yugular derecha y vena cava. Leve derrame pleural bilateral.